TC DE TÓRAX

DESCRIPCIÓN DE HALLAZGOS:
Vía aérea central permeable. Engrosamiento de paredes bronquiales y algunas imágenes de impactación mucosa en lóbulos inferiores. Tenues opacidades centrolobulillares en lóbulos superiores, trazas de enfisema. Corazón de tamaño normal, vasos mediastínicos de calibre conservados, calcificación leve de la aorta y las coronarias. No hay adenopatías hiliares, mediastínicas ni supraclaviculares.

IMPRESIÓN DIAGNÓSTICA:
Signos de bronquiolitis respiratoria asociada a leve enfisema. Alteración de la vía aérea caracterizada por engrosamiento parietal e impactación mucosa. Ateromatosis aortocoronaria.